HALLAZGOS: Árbol traqueo-bronquial principal permeable. Pulmones sin imágenes de condensación ni nódulos sospechosos. Pequeño nódulo de 3 mm en el segmento posterior del lóbulo superior derecho, estable. Cisura accesoria en el lóbulo inferior derecho. Superficies pleurales y pericardio sin alteraciones. Corazón de tamaño normal. Grandes vasos mediastínicos de trayecto y calibre normales. No se observa linfonodos mediastínicos aumentados de tamaño. Esqueleto torácico sin lesiones traumáticas ni infiltrativas evidentes. Hernia hiatal por deslizamiento. Hernia de Bochladek bilateral con contenido adiposo. Reservorio de quimioterapia en tejido subcutáneo en hemitórax derecho, con catéter con extremo distal insinuado en aurícula derecha.
IMPRESIÓN: Pequeño nódulo del lóbulo superior derecho, estable. Pequeña hernia hiatal.